Tomografía computada de tórax

Hallazgos:
Examen técnicamente adecuado, con buena opacificación de la arteria pulmonar y sus ramas. No se observan defectos de llene en el árbol arterial pulmonar compatibles con trombos. Tronco de la arteria pulmonar de 22 mm de diámetro. Relación VD/VI < 1. Ambos valores en rango normal. Grandes vasos mediastínicos de disposición normal. Aorta con multiples placas hipodensas y calcicas parietales, destacando a nivel de aorta descendente a 4,5 cm desde el nacimiento de la arteria subclavia izquierda extensa placa hipondensa, de superficie irregular, de 77 mm de diámetro mayor, con defecto en su tercio proximal de 7 mm de profundidad, visible hasta 2 mm antes de la pared posterior de aorta, sugerente de una ulceración a este nivel. No se identifica aumento de la densidad del tejido adiposo adyacente ni extravasación de contraste. No se observan linfonodos mediastínicos aumentados de tamaño. Corazón de tamaño normal. Árbol traqueo-bronquial principal permeable. Extenso enfisema paraseptal y centro lobulillar bilateral, de predominio apical. Bandas atelectásicas basales izquierdas.

Impresión:
Examen sin evidencias de tromboembolismo pulmonar. Extensa ateromatosis aórtica , observando placa con signos de ulceración a nivel de aorta descendente, según lo descrito. Enfisema paraseptal y centro lobulillar bilateral, de predominio apical.